TC de tórax
Descripción de hallazgos: Vía aérea principal permeable. Nódulo de 4 mm en el segmento lingular superior (imagen 112). Nódulo de 4 mm en el segmento lingular inferior (imagen 132). Nódulo de 5 mm en el segmento basal lateral del lóbulo inferior izquierdo (imagen 168). Dos nódulos de 3 mm en el segmento superior del lóbulo inferior derecho, inespecíficos (imágenes 129 y 131). Otros pequeños nódulos de 2 mm bilaterales en número mayor a 10. Nódulo calcificado de 3 mm en el segmento basal posterior del lóbulo inferior derecho, benigno (imagen 147). Opacidad lineal basal izquierda, posiblemente cicatricial. No se observa focos de condensación. No se observa derrame ni engrosamientos pleurales. Corazón de tamaño normal. Grandes vasos del mediastino de calibre normal, permeables. No se identifican adenopatías mediastínicas. No se identifican lesiones óseas destructivas. Aumento de densidad de partes blandas cervicales anteriores, de aspecto postquirúrgico.
Impresión: Nódulos pulmonares bilaterales que pueden corresponder a implantes secundarios.